TC de tórax
Antecedentes: Nódulo pulmonar solitario, tromboembolismo pulmonar. Se compara con examen de 2014.
Descripción de hallazgos: Vía aérea principal permeable. No se observa focos de condensación ni nódulos pulmonares sospechosos. No se observa derrame pleural. Cambios de aspecto secuelar pleuropulmonares bibasales, mayores a izquierda, de infarto pulmonar antiguo. Grandes vasos mediastínicos de calibre normal. Corazón de tamaño conservado, no se observa derrame pericárdico. Linfonodos mediastínicos de tamaño normal. Esqueleto torácico sin lesiones destructivas.
Impresión diagnóstica: Sin hallazgos significativos.